Hallazgos: Árbol tráqueo-bronquial principal permeable. Grandes vasos mediastínicos de trayecto y calibre normal. Dos nódulos de 3,5 mm en el segmento apical del LSD. Nódulo de 3 mm en el segmento anterior del LSD. Nódulo de 3,3 mm en el segmento basal lateral del LID. Nódulo de 3,4 mm en el segmento basal lateral del LII. Nódulo de 3,4 mm en el segmento superior del LII. No se observa derrame pleural. No se observa linfonodos mediastínicos aumentados de tamaño. Corazón de tamaño normal. Nódulo de 10 mm de diámetro en la glándula SSRR izquierda.
Impresión: Pequeños nódulos pulmonares de naturaleza indeterminada. Nódulo de la glándula SSRR izquierda.